Informe de TC de tórax

Hallazgos:
Adquisición con artefactos de movimiento lo que degrada la calidad de la imagen. Se logra adecuado contraste a nivel de arteria pulmonar y ramas segmentarias. No se observan defectos de llene sugerentes de trombos. Arteria pulmonar y aorta de calibre normal. Placas ateromatosas aorticas calcificadas Cámaras cardiacas de tamaño normal, sin desviación de septo y con relación VD/VI menor a 1. Árbol tráqueo-bronquial principal permeable. Dilatación cilíndrica de bronquios. Se observa una opacidad difusa en vidrio esmerilado de predominio basal simétrico, asociado a algunas imágenes de retículo periférico en lóbulos superiores y segmento superior de lóbulos inferiores. Tres nódulos en lóbulo superior derecho de hasta 4 mm. Cuatro nódulos de hasta 3 mm en lóbulo medio. Cinco nódulos de hasta 4 mm en lóbulo inferior derecho. Un nódulo de 2 mm en língula. Dos nódulos de hasta 5 mm de lóbulo inferior izquierdo. No se observa derrame pleural. No se observa linfonodos mediastínicos aumentados de tamaño.

Impresión:
Examen negativo para tromboembolismo pulmonar. Signos de enfermedad pulmonar difusa con vidrio esmerilado difuso de probable etiología inflamatoria. Nódulos pulmonares de naturaleza indeterminada.